Tomografía computada de tórax

Hallazgos:
Vía aérea principal permeable, con secreciones en la tráquea y bronquio fuente derecho. Engrosamiento difuso de las paredes bronquiales. Enfisema paraseptal sustancial y centroacinar confluente. En la periferia de los lóbulos inferiores se observa imágenes quísticas agrupadas, que pueden corresponder a panalización, especialmente a derecha. Atelectasias bibasales. No se observa nódulos pulmonares de carácter sospechoso. Derrame pleural laminar izquierdo. No se observa neumotórax. Grandes vasos mediastínicos permeables y de calibre conservado. Placas de ateroma parcialmente calcificadas parietales aórticas y en troncos supraaórticos. Corazón de tamaño normal, no se observa derrame pericárdico. Linfonodos mediastínicos de tamaño normal. No se observan lesiones óseas de aspecto agresivo.

Impresión:
Extenso enfisema y algunos signos de fibrosis pulmonar. Derrame pleural laminar izquierdo. Ateromatosis aórtica.